Informe de TC de tórax
Hallazgos: Vía aérea principal permeable, con discreto engrosamiento parietal bronquial y algunas secreciones en el lumen de la tráquea. En este control no se observa focos de condensación. Tenues focos de vidrio esmerilado en el segmento apicoposterior del lóbulo superior izquierdo. Atelectasia en banda en el lóbulo superior derecho. Atelectasia parcial del lóbulo medio, con bronquio central permeable. No se observa derrame pleural. Hernias diafragmáticas posteriores bilaterales con contenido adiposo. Grandes vasos mediastínicos permeables. Dilatación del tronco de la arteria pulmonar, mide 32 mm. Placas de ateroma calcificadas parietales aórticas. Corazón de tamaño conservado. Calcificación en el anillo mitral. No se observa derrame pericárdico. No se observaron adenopatías. Sin lesiones óseas de carácter agresivo.
Impresión diagnóstica: Atelectasia parcial del lóbulo medio. Tenue vidrio esmerilado del lóbulo superior izquierdo, que puede ser de origen inflamatorio. Dilatación de la arteria pulmonar. Ateromatosis aórtica.